Hallazgos:
Al comparar con examen del 27 de septiembre ha aumentado el compromiso en vidrio esmerilado y alveolar bilateral. No se observan imágenes de cavitación. Discreto derrame pleural bilateral. Grandes vasos de configuración y calibre normal. Tubo traqueal bien situado. Linfonodos mediastínicos levemente aumentados de tamaño. Vía venosa con extremo insinuado en aurícula.

Impresión:
Aumento del compromiso pulmonar al comparar con estudio previo.